TC de tórax
Hallazgos: Árbol traqueo-bronquial principal permeable. Atelectasias subsegmentarias lingular inferior y en los segmentos basales. No se observa focos de condensación. Nódulo pulmonar sólido de bordes bien definidos y contornos lisos, mide 6 mm en el segmento lateral del lóbulo inferior derecho (imagen 209). No se observan otros nódulos mayores a 6 mm. Superficies pleurales sin alteraciones. No se observa derrame pleural. Corazón de tamaño normal. Gruesas calcificaciones en la válvula aórtica. Extensa ateromatosis cálcica a nivel de la arteria descendente anterior, arteria coronaria derecha y en menor medida la circunfleja. Grandes vasos mediastínicos de trayecto y calibre conservado, aorta ascendente mide 34 mm de diámetro y el tronco de la arteria pulmonar 25 mm. Extensa ateromatosis cálcica a nivel de la raíz de la aorta y en el arco aórtico y en menor medida en aorta ascendente, descendente y vasos supraaórticos. Linfonodos paratraqueales derechos, de hasta 9 mm. No se observan linfonodos aumentados de tamaño. No se observa lesiones óseas traumáticas ni infiltrativas.
Impresión: Valvulopatía aórtica. Ateromatosis aorto coronaria y de los vasos supra-aórticos. Nódulo pulmonar derecho inespecífico que se sugiere controlar en 6-12 meses. Atelectasias subsegmentarias.